TC de tórax

Hallazgos:
Árbol traqueobronquial principal permeable. No se observa focos de condensación ni nódulos pulmonares sólidos mayores a 3 mm. Superficies pleurales y pericardio sin alteraciones. No se observa derrame pleural. Grandes vasos mediastínicos de trayecto y calibre conservados. Aorta ascendente mide 27 mm, descendente 18 mm y tronco de la arteria pulmonar 24 mm. No se observa linfonodos mediastínicos aumentados de tamaño. Pequeñas hernias diafragmáticas posteriores con contenido adiposo. Esqueleto torácico sin lesiones. Disminución difusa de la densidad del parénquima hepático, compatible con esteatosis.

Impresión:
TC de tórax sin hallazgos significativos.